Informe de TC de tórax

Hallazgos:
Árbol tráqueo-bronquial principal permeable. Grandes vasos mediastínicos de trayecto y calibre normal. Pulmones bien insuflados. En el segmento ápico-posterior del lóbulo superior izquierdo se observa extensa condensación con cavitación central de hasta 6 cm. En ambos lóbulo superiores y comprometiendo língula, se observa áreas parchadas de escasa cuantía, con opacidad que presenta un patrón de árbol en brote, de mayor cuantía a izquierda, adyacente a condensación cavitada. Asociado a disminución de volumen del lóbulo superior izquierdo. No se observa derrame pleural. Adenopatías mediastínicas peritraqueales, subcarinales y cervicales bilaterales. Corazón de tamaño normal. Bazo mide 13mm en su eje mayor.

Impresión diagnóstica:
Condensación pulmonar del lóbulo superior izquierdo, con cavitación central, asociado a disminución de volumen pulmonar, y áreas de árbol en brote en ambos lóbulos superiores y língula como signos de bronquiolitis infecciosa, con presencia de adenopatías mediastínicas. Considerar entre los diagnósticos diferenciales TBC. Bazo de tamaño en límite normal alto.